TOMOGRAFÍA COMPUTADA DE TÓRAX

HALLAZGOS:
Árbol traqueo-bronquial principal permeable. Extensa fibrosis pulmonar caracterizada por zonas de panalización de distribución subpleural, de predominio en las regiones basales, retículo y bronquiolectasias y bronquiectasias por tracción. Se aprecia aumento de densidad de las áreas parchadas de vidrio esmerilado en el lóbulo superior derecho, con pequeños focos de condensación. Se han resuelto las áreas en vidrio esmerilado perihiliares del lóbulo superior derecho. Se evidencia nuevos focos de relleno alveolar en el segmento superior del lóbulo inferior derecho, posterior del lóbulo superior derecho y en el segmento lateral del lóbulo medio. No se observa nódulos sospechosos. No se observa derrame pleural. Corazón de tamaño aumentado. Superficie pericárdica sin alteraciones. Adelgazamiento y dilatación aneurismática del tercio apical del VI, con una fina imagen lineal hipodensa subendocárdica. Tronco de la arteria pulmonar de 40 mm de diámetro. Ateromatosis calcificada de la aorta ascendente, descendente y arco aórtico, con placa ulcerada en su pared inferior. Ateromatosis extensa de las arterias coronarias y de los vasos supra-aórticos. Linfonodos mediastínicos sin cambios. Esqueleto torácico sin lesiones traumáticas ni infiltrativas evidentes. Alambres de esternotomía continuos. Clips de revascularización miocárdica.

IMPRESIÓN DIAGNÓSTICA:
Fibrosis pulmonar de patrón UIP. Dada la evolución, los focos de vidrio esmerilado y de relleno alveolar del pulmón derecho pudieran corresponder a neumonía organizada. Signos de hipertensión pulmonar. Cardiomegalia. Aneurisma apical del VI, de aspecto secuelar isquémico. Ateromatosis calcificada de arterias coronarias y de la aorta.